INFORME DE TC DE TÓRAX

ANTECEDENTES:
Artritis reumatoidea. Mononeuropatía múltiple en estudio.

HALLAZGOS:
Tráquea y bronquios permeables. No se observan focos de condensación. Nódulo de 6 mm de morfología triangular en el lóbulo inferior izquierdo (imagen 235). Nódulo de 6 mm morfología irregular en el lóbulo medio (imagen 186). Escasas opacidades con atenuación en vidrio esmerilado peribronquiales en el segmento superior del lóbulo inferior izquierdo. Banda atelectásica subsegmentaria basal derecha. Pequeña cicatriz parenquimatosa apical izquierda. Superficies pleurales normales. Aorta torácica y arteria pulmonar de calibre conservado. Corazón de tamaño normal. Linfonodos mediastínicos e hiliares sin alteraciones. Estructura ósea sin lesiones.

IMPRESIÓN:
Pequeños nódulos pulmonares inespecíficos. Escasas opacidades en vidrio esmerilado peribronquiales en el lóbulo inferior izquierdo de aspecto inflamatorio.